Tomografía computada de tórax
Hallazgos: Árbol traqueobronquial principal permeable. No se observa foco de condensación ni nódulos sospechosos. No hay derrame pleural. Corazón de tamaño normal. Superficie pericárdica sin alteraciones. Grandes vasos mediastínicos de trayecto y calibre conservados. No se observan adenopatías mediastínicas. En el esqueleto torácico no se observan lesiones óseas traumáticas ni destructivas.
Impresión: Examen sin hallazgos de significado patológico.